Hallazgos:
Vía aérea central permeable, sin lesiones endoluminales. No hay nódulos pulmonares, áreas de condensación ni signos de compromiso intersticial. Finas opacidades atelectásicas en las bases pulmonares. En el mediastino no se demuestran adenopatías, corazón y grandes vasos de calibre y trayecto normal. No hay adenopatías mediastínicas, axilares ni supraclaviculares. No observo lesiones óseas. Esófago torácico de características normales.

Impresión:
Sin evidencias de extensión torácica de su enfermedad de base.